INFORME DE TC DE TÓRAX

HALLAZGOS:
En el parénquima pulmonar persiste el patrón parenquimatoso reticular bilateral difuso y vidrio esmerilado sin cambios significativos al comparar con estudios previos. No se han agregado otras alteraciones. No se observa derrame pleural. Grandes vasos de configuración y calibre conservado. Corazón de tamaño normal. No se observa derrame pleural ni pericárdico.

IMPRESIÓN DIAGNÓSTICA:
Examen sin cambios al comparar con estudios previos.